Hallazgos:
Árbol traqueo-bronquial principal permeable, con engrosamiento difuso de paredes bronquiales. Ha sido resecado dos nódulos pulmonares derechos y se observan cicatrices quirúrgicas en el control actual. Leve derrame pleural derecho y un engrosamiento parenquimatosa basal, irregular y algo nodular sin calcificaciones. En el pulmón izquierdo se observan cambios quirúrgicos de resección pulmonar previa. El nódulo apical izquierda en relación a la elementos de sutura descritos previamente se mantiene estable. Se ha hecho evidente un nódulo sólido calcificado en el lóbulo inferior izquierdo, que mide 4 mm y medía 2 mm (imagen 170) Opacidad nodular basal izquierda, sin calcificación. Corazón de tamaño normal. Grandes vasos mediastínicos de calibre y trayecto normal cuales. No se observa linfonodos mediastínicos aumentados de tamaño. Esqueleto torácico sin lesiones infiltrativas evidentes. Fracturas antiguas del cuarto, quinto y séptimo arcos costales derechos. Fractura antigua del séptimo arco costal izquierdo. Gran hernia hiatal, conteniendo en estómago, páncreas y asas de colon transverso. Reservorio de quimioterapia sobre músculo pectoral mayor derecho, con catéter y el extremo distal en la vena cava superior.

Impresión:
Resección de nódulos pulmonares derechos. Nódulo superior izquierdo en relación a cambios quirúrgicos sin cambios. Nódulo sólido en segmento basal posterior del lóbulo inferior izquierdo de leve mayor tamaño en el estudio anterior. Leve derrame pleural derecho. Gran hernia diafragmática, sin variaciones.